TC DE TÓRAX

HALLAZGOS:
Traquea y vía aérea central permeables. Gruesa banda parenquimatosa retráctiles con calcificación en vértice pulmonar a ambos lados, moderado enfisema y distribución preferente centro-lobulillar y predominio en lóbulos superiores. Opacidad de relleno alveolar marginada por un área de vidrio esmerilado en el segmento ápico-posterior del lóbulo superior izquierdo, que probablemente corresponda a un foco neumónico, no presente en estudio previo (tomografía septiembre de 2013). Derrame pleural izquierdo de leve cuantía. En el segmento anterior del lóbulo superior derecho hay una opacidad nodular espiculada, de unos 10 mm, no visible en estudio previo. Persiste placa pleural derecha. Persiste sutura de alambre del esternón, y signos de recambio de la aorta ascendente. Vena cava superior izquierda, que recibe el drenaje de ambos troncos venosos, con ausencia de la vena cava superior derecha, esta drena hacia el seno coronario y tiene en su interior el catéter del reservorio de quimioterapia instalado en la pared torácica superior izquierda. Imágenes del abdomen superior muestran múltiples quistes renales derechos.

IMPRESIÓN:
Imagen sugerente de un foco neumónico del lóbulo superior izquierdo. Nódulo espiculado del lóbulo superior derecho que probablemente también sea de origen inflamatorio, se sugiere controlar con tomografía en 3 meses. Moderado enfisema pulmonar, gruesas cicatrices parenquimatosas pulmonares biapicales.